Tomografía computada de tórax
Hallazgos: Tráquea y bronquios principales permeables. Se observa tenues pequeñas áreas en vidrio esmerilado, distribuida principalmente en segmento anterior del lóbulo superior derecho. Enfisema centrolobulillar bilateral, de predominio en lóbulos superiores y de mayor representación a derecha, en el contexto de enfermedad asociada al tabaco. No se identifica focos de condensación en forma bilateral. Pequeño nódulo menor a 3 mm de diámetro en segmento basal posterior del lóbulo inferior izquierdo. No se observa derrame pleural. Corazón de tamaño normal. No se observa derrame pericárdico. Grandes vasos mediastínicos de calibre normal. El cayado aórtico presenta algunas placas de ateroma calcificadas. No se identifica linfonodos mediastínicos mayores de 10 mm de diámetro. El esófago se observa discretamente dilatado, mayormente representado hacia sus dos tercios inferiores en el contexto de su patología de base. En los cortes superiores del abdomen se identifica una imagen quística de 39 mm en el riñón izquierdo.
Impresión diagnóstica: Signos de enfisema pulmonar asociado a algunas opacidades centrolobulillares en vidrio esmerilado, probablemente en el contexto de antecedente de tabaquismo. Pequeño nódulo pulmonar en el lóbulo inferior izquierdo, de aspecto benigno. Ateromatosis cálcica de la aorta. Dilatación esofágica en el contexto de patología de base. Imagen quística renal izquierda.